Tomografía computada de tórax
Descripción de hallazgos: Se logra adecuada opacificación de la arteria pulmonar y sus ramas principales. Menor opacificación de la rama de la arteria pulmonar para los segmentos basales lateral y posterior del lóbulo inferior derecho. En adquisición más tardía se aprecia representación parcial de estas estructuras vasculares, lo que puede estar dado por artefacto de flujo o menos posiblemente por trombosis crónica. Tronco de la arteria pulmonar aumentada de calibre, mide 32 mm. Cambios postquirúrgicos de reemplazo anular mitral, exclusión orejuela izquierda y revascularización miocárdica. VD de tamaño conservado. Dilatación del cavidades cardíacas izquierdas. Extensas calcificaciones en vasos coronarios. No se observa derrame pericárdico. Tronco de la arteria pulmonar levemente dilatado, mide 32 mm. No identifico adenopatías mediastínicas. Árbol traqueo-bronquial principal permeable. Engrosamiento liso de los septos bilaterales y algunas opacidades en vidrio esmerilado en regiones basales, de aspecto congestivo. Persiste el moderado derrame pleural derecho, así como las imágenes de consolidación del lóbulo inferior derecho y segmento medial del lóbulo medio asociadas a pérdida de volumen. Se ha agregado leve derrame pleural izquierdo. aorta de calibre conservada, con placas de ateromas calcificadas. Calcificaciones en origen de los vasos supraaórticos. Adenopatía hiliar derecha de 15 mm. Esqueleto torácico sin lesiones traumáticas ni infiltrativas evidentes. Suturas de esternotomía en línea media.
Impresión: Estudio sin signos categóricod de tromboembolismo pulmonar agudo. Menor opacificación de ramas de la arteria pulmonar para segmentos basales del lóbulo inferior derecho, que pudiera estar determinado por menor flujo. Parece menos probable trombosis crónica. Moderado derrame pleural derecho asociado a consolidación lobar inferior izquierda y parcial del lóbulo medio. Se ha agragado leve derrame pleural izquierdo. Signos de congestión pulmonar. Cardiomegalia con dilatación de cavidades izquierdas. Cambios postquirúrgicos de reemplazo del anillo mitral, cierre de orejuela izquierda y revascularización miocárdica. Ateromatosis aorto-coronaria y de vasos supraaórticos. Dilatación del tronco de la arteria pulmonar.